TC de tórax

Antecedentes clínicos:
CA de colon. Control.

Hallazgos:
Tráquea y bronquios permeables, de calibre conservado. Parénquima pulmonar sin focos de condensación ni nódulos sospechosos. Superficies pleurales normales, sin derrame Grandes vasos mediastínicos y corazón sin cambios. Persisten linfonodos retrocrurales y supraclaviculares levemente aumentados de tamaño, sin variaciones en los controles. No se observan lesiones óseas. Pequeños nódulos tiroideos.

Impresión diagnóstica:
Examen sin cambios al comparar con estudios previos.